Informe de TC de tórax

Hallazgos:
Árbol traqueo-bronquial principal permeable. No se identifican focos de condensación ni nódulos pulmonares sospechosos mayores de 5 mm. Bandas atelectásicas en lóbulo superior derecho y atelectasias subsegmentarias en ambas bases pulmonares, mayor a izquierda. Leve derrame pleural izquierdo. No se observa derrame pleural derecho significativo ni neumotórax. Pericardio sin alteraciones. Corazón de tamaño normal. Calcificaciones en vasos coronarios. Grandes vasos mediastínicos de calibre y trayecto conservado. Placas ateromatosas calcificadas aórticas y en troncos arteriales supraaórticos, estos últimos marcadamente elongados. Tronco de la arteria pulmonar de calibre normal. No se identifican adenopatías mediastínicas. Pequeños linfonodos retrocrurales de hasta 6 mm. Fracturas por aplastamiento del cuerpo vertebral de T7, de la plataforma superior y del margen izquierdo del cuerpo de T8, de las apófisis transversas derechas de T1 a T7 y de T9 aT10 derechas. Fracturas de los arcos costales 5°, 6°,8° y 9° a derecha y 1°, 7° y 9° a izquierda. Fractura impactada del cuerpo del esternón a nivel de su tercio medio.

Impresión diagnóstica:
Ateromatosis aortocoronaria y de vasos supraaórticos. Numerosas fracturas en esqueleto torácico axial y periférico.